TC DE TÓRAX
HALLAZGOS: Árbol tráqueo-bronquial principal permeable. Pulmones bien insuflados, sin imágenes de condensación Tenues opacidades nodulares en vidrio esmerilado superiores izquierdas, una de 3 mm apicoposterior y otra de 5 mm en segmento superior del lóbulo inferior izquierdo. No se observa derrame pleural ni neumotorax. No se observa linfonodos mediastínicos aumentados de tamaño. Grandes vasos mediastínicos de trayecto y calibre normal. Corazón de tamaño normal.
IMPRESIÓN DIAGNÓSTICA: No se observan hallazgos sospechosos de vasculitis. Pequeñas opacidades nodulares subsólidas superiores izquierda. Se sugiere control en plazo menor a 1 año